Hallazgos: Tráquea y bronquios principales permeables. No se observan imágenes de condensación. No se observan nódulos pulmonares sospechosos. Finas opacidades reticulares subpleurales de predominio en bases pulmonares asociada a mínimo vidrio esmerilado. Pericardio sin alteraciones. No se observa derrame pleural. Tronco arterial pulmonar mide 28 mm. Grandes vasos mediastínicos de calibre y trayecto normales. No se observan adenopatías mediastínicas. Esqueleto torácico sin lesiones destructivas ni infiltrativas. Cambios degenerativos en columna dorsal. Leve dilatación del esófago. Aumento del tamaño de la glándula tiroides.
Impresión: Escasas opacidades reticulares periféricas basales que podrían estar en contexto de un compromiso intersticial inicial. Bocio leve.